Hallazgos:
El árbol tráqueo bronquial principal se observa permeable. Extensas areas de relleno alveolar con broncograma aereo en los segmentos anterior y posterio de lobulo superior derecho y los segmentos lingulares del lobulo superior izquierdo. Además existen otros focos de condensación más pequeños en los segmento anterior del lobulo superior derecho y apicoposterior del lobulo superior izquierdo y lobulo medio, marginando estas áreas hay focos de atenuación en vidrio esmerilado. En el espesor de las áreas condensadas se ve escasos espacios aéreos que parecen corresponder a bulas o lesiones quísticas. El lobulo inferior izquierdo presenta disminución de volumen, y su parénquima se ve reemplazado por múltiples lesiones quísticas y bronquiectasias. Elevación del hemidiafragma izquierdo. Se observan algunas adenopatias mediastinicas paratraqueal izquierda, subcarinal y en la ventana aorto pulmonar. Corazón de tamaño normal. No observo derrame pericárdico ni pleural.

Impresión diagnóstica:
Focos de condensación múltiples con escasa evolutividad radiológica respecto a exámenes previos, el diagnostico diferencial incluye el CA bronquioloalveolar y la vasculitis. Atelectasia cicatrizal del LII.